Tomografía computada de tórax

Descripción de hallazgos:
Examen técnicamente adecuado, con buena opacificación de la arteria pulmonar y sus ramas. No se observa defectos de llene sugerentes de trombos. Tronco de la arteria pulmonar de 30 mm de diámetro, sin cambios. Cámaras cardiacas de tamaño conservado, con relación VD/VI < 1. Resto de los grandes vasos mediastínicos de calibre normal. Placas parietales mixtas en aorta. Prominencia de arterias bronquiales, miden hasta 2,5 mm, sin cambios. Adenopatía hiliar derecha de 11 mm y subcarinal de 13 mm. Superficies pleurales y pericardio sin alteraciones. Tubo endotraqueal con extremo distal a 24 mm de la carina. Engrosamiento de las paredes bronquiales. Se ha agregado abundante contenido endoluminal que determina oclusión parcial de tráquea distal y bronquios fuentes, y prácticamente total de bronquios segmentarios de ambos lóbulos inferiores, siendo mayor a izquierda. Tapones mucosos en lóbulos superiores, LM y língula. Persisten los extensos focos de condensación de ambos lóbulos inferiores, con componente atelectásico mayor a izquierda. Aumento de las opacidades parcheadas y nodulares centrolobulillares difusas en vidrio esmerilado, así como las pequeñas condensaciones en todos los restantes segmentos pulmonares, especialmente en LM y língula respecto a estudio previo. Leve enfisema centroacinar. Bocio tiroideo multinodular estable. Sonda enteral con extremo distal infradiafragmático. Catéter venoso central yugular derecho con extremo distal de la vena cava superior. Se ha instalado un catéter epicutáneo derecho con extremo distal en vena cava superior. Fracturas costales recientes no desplazadas, sin cambios.

Impresión:
Examen sin evidencia de tromboembolismo pulmonar. Abundante contenido endoluminal que ocluye en forma parcial tráquea distal y bronquios fuentes, y casi completamente el árbol bronquial de ambos lóbulos inferiores. Progresión del compromiso parenquimatoso pulmonar, especialmente en lóbulo medio y língula. Persisten extensas condensaciones en lóbulos inferiores. Adenopatías mediastínicas e hiliar derecha, de aspecto reactivo. Resto del estudio sin cambios significativos.